Informe de TC de tórax

Descripción de hallazgos:
Árbol tráqueo-bronquial principal permeable. Grandes vasos mediastínicos de trayecto y calibre normal. Pulmones bien insuflados, sin imágenes de condensación. Imagen quistica de 10 mm en segmento apical del lóbulo superior derecho. Imagen lineal densa de aspecto residual en el lóbulo inferior derecho. Atelectasia subsegmentaria basal izquierda. No se observa derrame pleural. Linfonodos hiliar derecho, prevascular derecho y paraesofagico izquierdo de hasta 11 mm. Corazón de tamaño normal. Aumento de tamaño del lóbulo tiroideo derecho con extensión al mediastino, sin alteración definida de la estructura. Nódulo hipodenso tiroideo parcialmente calcificado derecho de 9 mm. Catéter venoso yugular izquierdo con extremo en aurícula derecha. Calcificación de 10 mm en el espesor del músculo supraespinoso derecho.

Impresión:
Atelectasias subsegmentarias en lóbulos inferiores. Linfonodos hiliares y mediastínicos levemente aumentados de tamaño. Nódulo tiroideo derecho.